Informe de TC de tórax

Descripción de hallazgos:
Arbol traqueobronquial principal permeable. No se observan nódulos pulmonares. No hay signos de derrame pleural ni neumotórax. Corazón de tamaño normal. No se observan adenopatías mediastínicas.

Impresión diagnóstica:
Examen sin evidencias de diseminación intratorácica.